Tomografía computada de tórax
Hallazgos: Árbol traqueo-bronquial principal permeable. Condensaciones bilaterales y multifocales, con algunos focos subpleurales, asociado a extenso patrón de vidrio esmerilado bilateral de predominio central y en lóbulos superiores. Foco de condensación con una pequeña cavitación en el segmento superior del lóbulo inferior derecho. No se observa derrame pleural ni derrame pericárdico. Corazón de tamaño normal. Tronco de la arteria pulmonar y aorta de calibre normal. Linfonodos mediastínicos levemente aumentados de tamaño. No se observa lesiones traumáticas ni infiltrativas evidentes.
Impresión diagnóstica: Condensaciones y patrón de vidrio esmerilado descrito, con aspecto de un compromiso infeccioso. Considerar germen oportunista.